Informe de TC de tórax

Descripción de hallazgos:
Árbol traqueo- bronquial principal permeable. No se observa imágenes de condensación. Nódulos pulmonares sólidos de hasta 4 mm, en el segmento basal posterior del lóbulo inferior izquierdo (imagen 213), en el segmento anterior del lóbulo superior izquierdo (imagen 68) y en el segmento posterior del lóbulo superior derecho (imagen 102), sin cambios respecto a estudio previo. Nódulo poligonal subpleural en el segmento basal posterior del lóbulo inferior izquierdo con aspecto de linfonodo, mide 6 mm, sin cambios. Superficies pleurales y pericardio sin alteraciones. Corazón de tamaño normal. Grandes vasos mediastínicos de calibre normal. No se observa linfonodos mediastínicos aumentados de tamaño. Esqueleto torácico sin lesiones.

Impresión:
Pequeños nódulos pulmonares bilaterales de naturaleza indeterminada, sin cambios.